Tomografía computada de tórax
Descripción de hallazgos: Reservorio de quimioterapia en región pectoral derecha, con extremo distal en vena cava superior Árbol traqueo-bronquial principal permeable Ascenso diafragma izquierdo, asociado a atelectasias subsegmentarias bibasales. Tenue retículo sub-pleural en zonas de decúbito, secundario a hipoventilación. Bronquiectasias por tracción a nivel de língula, segmento basal posterior del lóbulo inferior izquierdo y lóbulo medio derecho, de tipo residual sin cambios, Se observa opacidad en vidrio esmerilado de 10x6x7 mm con bordes irregulares, en segmento apical de lóbulo superior derecho, no presente en examen del 28/10/2015. Nódulo del segmento superior del lóbulo inferior derecho (imagen 74), sin cambios respecto a examen previo. Nódulo del lóbulo medio (imagen 74) y subpleural del lóbulo inferior derecho (imagen 105), sin cambios. Superficies pleurales y pericardio sin alteraciones. Corazón de tamaño normal. Grandes vasos mediastínicos de calibre y trayecto normales. Hernia hiatal Esqueleto torácico con cambios degenerativos. Sin lesiones traumáticas ni infiltrativas visibles.
Impresión: Foco de vidrio esmerilado apical derecho inespecífico, posiblemente de origen inflamatorio. Resto de examen sin cambios significativos.